TC de tórax
Descripción de hallazgos: Vía aérea principal permeable. Derrame pleural bilateral leve a moderado, algo mayor a derecha, asociado a atelectasia parcial de los lóbulos inferiores. Nódulo calcificado de 6 mm en el segmento basal anterior del lóbulo inferior derecho, benigno. Otro pequeño nódulo calcificado de 2 mm en el lóbulo medio, también benigno. Bandas parenquimatosas apicales derechas, asociadas a algunas calcificaciones y leve engrosamiento pleural, de aspecto residual. No se observa nódulos pulmonares sospechosos. Grandes vasos mediastínicos de calibre conservado, con calcificaciones aórticas. Arteria subclavia derecha aberrante como variante anatómica. Corazón de tamaño normal. Calcificaciones coronarias. Leve derrame pericárdico. No se linfonodos mediastínicos de tamaño normal. Sonda enteral avanzadaa abdomen. Catéteres yugulares bilaterales, con extremos distales en vena cava superior. Esqueleto torácico sin lesiones destructivas. Pequeña hernia hiatal por deslizamiento.
Impresión: Leve a moderado derrame pleural bilateral. Leve derrame pericárdico. Ateromatosis aortocoronaria.